Tomografía computada de tórax
Hallazgos: Árbol tráqueo-bronquial principal permeable. Grandes vasos mediastínicos de trayecto y calibre normal. Calcificaciones parietales del arco aórtico y en arterias coronarias. Signos de enfermedad pulmonar intersticial caracterizada por opacidades lineales e interfases irregulares de predominio cortical periférico, asociado a bronquiectasias por tracción. No se observa panalización, nódulos ni zonas de atrapamiento aéreo. Aumento de atenuación en vidrio esmerilado en las mismas zonas de reticulado. Las alteraciones descritas predominan en las regiones medias y respetan en forma relativa las bases. Quistes asilados bilaterales. No se observa derrame pleural. No se observa linfonodos mediastínicos aumentados de tamaño. Corazón de tamaño normal. Calcificación de linfonodo axilar izquierdo
Impresión diagnóstica: Signos de enfermedad intersticial fibrosa con patrón no consistente con UIP.